Informe de TC de tórax
Hallazgos: Tráquea y bronquios permeables, de calibre normal. Leve engrosamiento bronquial bilateral. Parénquima pulmonar sin focos de condensación, nódulos sospechosos o signos de enfermedad intersticial. Superficies pleurales normales, sin derrame. Grandes vasos del mediastino de trayecto y calibre conservado. Corazón de tamaño normal. Leve cantidad de líquido pericárdico, en rango fisiológico. Linfonodos subcarinal aumentado de tamaño, mide 14 mm. Aparentemente existen también adenopatías hiliares, que se confunden con la vascularización pulmonar. Adenopatías axilares bilaterales, de hasta 12 mm en el eje menor. Esófago de calibre conservado. No se observan lesiones óseas.
Impresión: Examen sin hallazgos sugerentes de enfermedad intersticial. Adenopatía subcarinal y aparentemente también hiliares. Adenopatías axilares bilaterales.